Tomografía computada de tórax

Hallazgos:
Adecuado contraste de arteria pulmonar y ramas segmentarias. No se observan defectos de llene sugerentes de trombos. Arteria pulmonar de calibre normal, mide 22 mm en el tronco. Cámaras cardiacas de tamaño normal, con relación VD/VI menor a 1. Árbol tráqueo-bronquial principal permeable. Grandes vasos mediastínicos de trayecto y calibre normales, con algunas placas de ateroma calcificadas parietales. Pulmones bien insuflados, sin imágenes de condensación. No se observa derrame pleural ni neumotórax. No se observa linfonodos mediastínicos aumentados de tamaño. A nivel paraesofágico inferior izquierdo se observa una imagen redondeada hipodensa, de contenido homogéneo, bien delimitada de aproximadamente 33 mm, de aspecto quístico, en estrecho contacto con el esófago pero que impresiona no comunicada con éste. Hernia hiatal por deslizamiento.

Impresión:
Examen negativo para tromboembolismo pulmonar. Imagen hipodensa paraesofágica izquierda que podría corresponder a un quiste de duplicación esofágico o a una colección líquida. Hernia hiatal por deslizamiento.